Informe de TC de tórax

Hallazgos:
Pulmones hipoinsuflados y con artefacto de movimiento. Árbol traqueobronquial principal permeable. Escasas secreciones en el tercio superior traqueal. Tubo traqueal con extremo distal a 46 mm de la carina. Foco de condensación en el segmento apicoposterior del lóbulo superior izquierdo, en el segmento superior del LII y en los segmentos basales posteriores en ambos lóbulos inferiores. Algunas opacidades nodulares centrolobulillares agrupadas en el lóbulo inferior izquierdo y en el segmento apicoposterior del lóbulo superior izquierdo. Trazas de enfisema centrolobulillar en lóbulo medio. No se observan nódulos pulmonares de aspecto sospechoso. Derrame pleural laminar bilateral, levemente mayor izquierda. Sin engrosamientos pleurales. Grandes vasos mediastínicos de trayecto y calibre habitual. Mínima ateromatosis cálcica aórtica. Corazón de tamaño normal. Sin derrame pericárdico. No se observan linfonodos mediastínicos aumentados de tamaño. Linfonodo paracardíaco derecho de 5 mm, inespecífico. Esqueleto óseo torácico sin lesiones de aspecto agresivo. Catéter venoso yugular derecho con extremo distal en unión cavo atrial.

Impresión diagnóstica:
Neumonía multifocal de predominio izquierdo y signos de bronquiolitis, de probable etiología infecciosa.